TOMOGRAFÍA COMPUTADA DE TÓRAX
DESCRIPCIÓN DE HALLAZGOS: Tráquea y bronquios principales permeables. Estructuras vasculares mediastínicas de trayecto y calibre normales. Escasas placas calcificadas en arco aórtico distal y aorta descendente proximal. No se observa contacto de los grandes vasos mediastínicos con el esternón. En el tercio distal del cuerpo del esternón se observa una zona de discontinuidad sugerente de secuela de fractura, con leve desplazamiento anterior del segmento distal y reabsorción ósea de los márgenes. El pericardio se observa adherido a ese nivel, y la orejuela auricular derecha en estrecho contacto con la pared posterior del esternón. Derrame pericárdico moderado. Auricula derecha dilatada. Calcificaciones en arterias coronarias. No se observa linfonodos mediastínicos aumentados de tamaño. No se observan nódulos pulmonares sospechosos. Finas bandas atelectásicas en las bases pulmonares.